TC de tórax

Descripción de hallazgos:
Desviación de la tráquea a derecha por secuelas atelectásicas retráctiles apicales. Bronquios principales permeables. Bronquiectasias de predominio apicales y en la língula, presentan discreto aumento de grosor de su pared y evidencia de algunas impactaciones mucosas distales. Atelectasia cicatricial completa del lóbulo superior derecho, y lóbulo medio, y parcial del lóbulo superior izquierdo. Parénquima pulmonar restante presenta atenuación en mosaico en secuencias espirativas asociado a imágenes de árbol en brote en las mismas localizaciones , consistente con atrapamiento aéreo. Adenopatías calcificadas subcarinales y paratraqueales izquierdas. Aumento de calibre del tronco de la arteria pulmonar. Ateromatosis del cayado aórtico, subclavia izquierda y aorta descendente. Calcificaciones leves del anillo mitral. Hernia hiatal por deslizamiento, dilatación del esófago torácico, con contenido alimentario escaso.

Impresión:
Extensa atelectasia cicatricial de lóbulos superiores y lóbulo medio. Alteración difusa de la vía aérea caracterizada por bronquiectasias, atrapamiento aéreo, e imágenes de impactación mucosa, sin cambios significativos. Signos de hipertensión pulmonar. Hernia hiatal por deslizamiento, signos de trastorno motor esofágico. Ateromatosis del cayado aórtico y del anillo mitral.